TC de tórax

Hallazgos:
Vía aérea principal traqueo-bronqueal permeable. Algunas secreciones en traquea que se modifican post tos. No se observan imágenes de condensación, ni nódulos sospechosos. Pequeña imagen de aumento de grosor focal de pleura (img. 32) Corazón de tamaño normal. Engrosamiento y calcificaciones en la válvula aórtica. Silueta pericárdica sin alteraciones. Aorta ascendente dilatada mide 47mm. El tronco de la arteria pulmonar mide 20 mm. Esófago levemente dilatado, con contenido en su interior. No se observan linfonodos mediastínicos mayores a 10 mm. Linfonodo calcificado axilar izquierdo. Adenopatía cervical inferior izquierda de 14 mm. Esqueleto torácico sin lesiones destructivas. Cambios degenerativos en segmentos de columna dorsal.

Impresión:
Valvulopatía aórtica. Aneurisma de aorta ascendente. Adenopatía cervical inferior izquierda.